Tomografía computada de tórax

Descripción de hallazgos:
El árbol traqueo bronquial principal permeable. No se observa focos de condensación. Las estructuras vasculares mediastínicas no presentan alteraciones, salvo algunas placas calcificadas en las paredes aórticas. No se observa linfonodos mediastínicos aumentados de tamaño. No se observa derrame pleural. Espondilosis dorsal.